Hallazgos:
Árbol tráqueo-bronquial principal permeable. Pulmones adecuadamente insuflados, sin imágenes de condensación. Algunas áreas de engrosamiento bronquial y bronquilectasias en los segmentos medial del LM, basal medial del lóbulo inferior izquierdo, apical del LSI y segmento basal anterior del LSD, esta última asociadas a tenue vidrio esmerilado. Nódulos sólido cisural derecho, de 7 mm de diámetro, de forma poligonal y pequeño nódulo sólido pleural de 3 mm de diámetro, adyacente a la língula superior, compatibles con linfonodos. Superficies pleurales y pericardio sin alteraciones. Corazón de tamaño normal. Grandes vasos mediastínicos de trayecto y calibre normales. Pequeñas placas de ateroma calcificadas en arterias coronarias, aorta y en la raíz de los vasos supra-aórticos. No se observan linfonodos mediastínicos aumentados de tamaño. Esqueleto torácico sin lesiones traumáticas ni infiltrativas evidentes. Leves cambios degenerativos de la columna dorsal. Cambios post quirúrgicos de mastectomía izquierda. En imágenes de abdomen superior se observa disminución difusa de la densidad del hígado.

Impresión diagnóstica:
Bronquiolectasias y engrosamiento bronquial , asociado a algunos focos de bronquiolitis, sugerente de enfermedad de la vía aérea pequeña. Esteatosis hepática difusa.